HALLAZGOS:
Árbol tráqueo bronquial principal permeable. Bronquiectasias cilíndricas en los lóbulos superiores y lóbulo inferior derecho. No se observa focos de condensación. Bandas parenquimatosas en ambos lóbulos inferiores, de aspecto cicatricial, sin cambios. En el segmento superior del lóbulo inferior izquierdo, persiste sin cambios el nódulo sólido, bien definido, de 7 mm (imagen 108). Nódulos de 2 y 3 mm en los segmentos apicoposterior del lóbulo superior izquierdo (imagen 75), posterior del lóbulo superior derecho (imagen 156), lateral del lóbulo medio (195), basal posterior del lóbulo inferior derecho (imagen 241), presentes en estudio previo, sin cambios. Nódulo basal derecho calcificado, de 4 mm, presente en estudio previo, sin significado patológico. Algunos linfonodos mediastínicos e hilares derechos calcificados, menores de 10 mm, sin cambios. No se observa lesiones óseas destructivas. Incurvación escoliótica de columna dorsolumbar en S itálica. Glándula tiroides de tamaño aumentado y con nódulos, sin variaciones. Corazón de tamaño normal. Calcificaciones en arterias coronarias. Leve engrosamiento pericárdico. Placas de ateroma calcificadas parietales aórticas.

IMPRESIÓN DIAGNÓSTICA:
Control de nódulos pulmonares, sin variación respecto a estudio disponible de noviembre de 2016. Bronquiectasias bilaterales. Bocio multinodular. Ateromatosis aortocoronaria.